Hallazgos: Árbol tráqueo-bronquial principal permeable. Grandes vasos mediastínicos de trayecto y calibre normal. Pulmones bien insuflados, sin sombras de condensación Nódulo paracisural del segmento lateral del lóbulo medio, que mide 3 mm. No se observa derrame pleural. Placas ateroma calcificado en arco aortico. No se observa linfonodos mediastínicos aumentados de tamaño. Corazón de tamaño normal.
Impresión: Pequeño nódulo paracisural del lóbulo medio, sin cambios respecto a examen previo.